TC de tórax
Hallazgos: Pulmones adecuadamente insuflados. Tráquea y bronquios principales permeables, de calibre normal. No se observa imágenes nodulares ni focos de condensación. Leve enfisema paraseptal en los lóbulos superiores. Bandas atelectásicas en ambos lóbulos inferiores. Estructuras vasculares permeables, de calibre normal. Corazón de tamaño normal. No se observan linfonodos aumentados de tamaño. No se observa derrame pleural ni neumotórax. Fracturas costales derechas consolidades.
Impresión: Leve enfisema paraseptal lóbulo superior derecho.